Informe de TC de tórax

Hallazgos:
Traquea y bronquios permeables, de calibre conservado. Parénquima pulmonar de estructura normal, sin focos de condensación ni nódulos sospechosos. Opacidades nodulares de 6 y 7 mm en la base derecha, sin cambios desde el año 2010. No se observa derrame pleural. Grandes vasos del mediastino y corazón sin cambios. No se observan adenopatías mediastínicas. Bocio nodular. Lesiones focales hepáticas con aspecto de hemangiomas.

Impresión:
Examen sin cambios al comparar con estudios previos.